Hallazgos:
Árbol traqueo-bronquial principal permeable. Secreciones en el bronquio interlobar. Pulmones adecuadamente insuflados, sin imágenes de condensación. Enfisema pulmonar centrolobulillar y paraseptal. Leves opacidades reticulares intralobulillares periféricas bibasales, posiblemente originadas por el decúbito. Bandas atelectásicas en lóbulo medio y basales bilaterales. Nódulo de 6 mm en segmento basal lateral del LID, de carácter benigno (imagen 240). Nódulo de 4 mm en segmento anterior de LSI, (imagen 189). Superficies pleurales sin alteraciones. Corazón de tamaño normal. y pericardio sin alteraciones. Grandes vasos mediastínicos de trayecto y calibre normales. Calcificaciones parietales aorticas. Las adenopatías hiliares han disminuido de tamaño al comparar con examen previo, particular mente las del lado derecho. No se observan adenopatías mediastínicas. Calcificaciones en linfonodos prevascular, paratraqueal inferior y subcarinales. Esqueleto torácico sin lesiones.

Impresión diagnóstica:
Adenopatías hiliares de menor tamaño respecto a estudio previo. Nódulo en LSI de naturaleza indeterminada, sin cambios. Bandas atelectásicas en lóbulo medio y bibasales. Ateromatosis calcica aortica.